TOMOGRAFÍA COMPUTADA DE TÓRAX

HALLAZGOS:
Vía aérea principal permeable. No se observa focos de condensación ni nódulos pulmonares mayores de 4 mm. No se observa derrame pleural. Grandes vasos del mediastino permeables y de calibre conservado. Reservorio subcutáneo torácico anterior izquierdo, con catéter con extremo en vena innominada. Corazón de tamaño normal. Linfonodos mediastínicos normales. Persiste el compromiso óseo difuso torácico y el aplastamiento vertebral antes descritos, sin cambios.

IMPRESIÓN DIAGNÓSTICA:
Examen sin variaciones respecto de estudio previo.